INFORME DE TC DE TÓRAX

HALLAZGOS:
Árbol traqueo bronquial principal permeable. Pequeña opacidad focal irregular de 12 mm en segmento apicoposterior del lóbulo superior izquierda (imagen 64), posiblemente inflamatoria. Condensación y atelectasia casi total del lóbulo inferior izquierdo y de los segmentos basales del inferior derecho, con bronquios permeables. Atelectasias subsegmentarios en lóbulo medio y língula. Leve derrame pleural bilateral, mayor a izquierda. Corazón de tamaño normal. No se observa derrame pericardio. Grandes vasos mediastínicos de trayecto y calibre normales. No se observa linfonodos mediastínicos aumentados de tamaño. Esqueleto torácico sin lesiones traumáticas ni destructivas. Signos de daño hepático crónico y moderada ascitis.

IMPRESIÓN:
Leve derrame pleural bilateral, mayor a izquierda. Condensación y atelectasia parcial de los lóbulos inferiores.